Descripción de hallazgos: Árbol traqueo-bronquial principal permeable. No se observan imágenes de condensación, ni nódulo sospechoso de malignidad. Superficies pleurales y pericardio sin alteraciones. Corazón de tamaño normal. Aumento de densidad del tejido adiposo compatible con restos del timo. Grandes vasos mediastínicos de calibre y trayecto conservado. No se observan adenopatías mediastínicas. Esqueleto torácico sin lesiones ni infiltrativas evidentes.
Impresión diagnóstica: Examen negativo para diseminación pulmonar.